Tomografía computada de tórax
Hallazgos: Árbol traqueo bronquial principal permeable. Pulmones sin imágenes de condensación ni nódulos. Superficies pleurales y pericardio sin alteraciones. Corazón de tamaño normal. Grandes vasos mediastínicos de trayecto y calibre normales. Placas de ateroma hipodensas en aorta descendente y origen de arteria subclavia izquierda. No se observa linfonodos mediastínicos aumentados de tamaño. Esqueleto torácico sin lesiones infiltrativas, cambios degenerativos de columna dorsal.
Impresión: Ateromatosis aórtica.